Informe de TC de tórax
Hallazgos: Examen técnicamente adecuado, con buena opacificación de la arteria pulmonar y sus ramas. No se observan defectos de llene en el árbol arterial pulmonar compatibles con trombos. Tronco de la arteria pulmonar de 24 m de diámetro. Cámaras cardiacas de tamaño conservado, con relación VD/VI < 1. Vía aérea central principal permeable. Evaluación parenquimatosa pulmonar limitada por artefacto de movimiento e hipoinsuflación. En este contexto se identifica en la periferia del segmento posterior del lóbulo superior derecho un foco de condensación y vidrio esmerilado de distribución peribroncovascular. No se identifican nódulos mayores de 6 mm. Grandes vasos mediastínicos sin alteraciones. Adenopatías paratraqueales inferiores derechas, hiliares bilaterales y subcarinales de hasta 13 mm. Superficies pleurales y pericardio sin alteraciones. Esqueleto torácico sin lesiones agresivas. Focos de enostosis en cabeza humeral derecha.
Impresión: Examen sin evidencias de tromboembolismo pulmonar. Foco de condensación en el lóbulo superior derecho de aspecto infeccioso-inflamatorio. Adenopatías mediastínicas e hiliares bilaterales, que pudieran ser reactivas.